Hallazgos: Árbol traqueo-bronquial principal permeable. Pulmones adecuadamente insuflados, sin imágenes de condensación. Atelectasia lineal basal derecha. Nódulos pulmonares de 5 y 4 mm (imágenes 80 y 102) sin cambios significativos respecto a estudios previos. Calcificaciones pleurales focales a derecha de hasta 4 mm de diámetro en su eje menor. Imagen de 5 mm de diámetro en su eje menor que ha aumentado levemente de tamaño en comparación con estudio previo. No se observa derrame pleural. Corazón de tamaño normal. Pericardio sin alteraciones. Grandes vasos mediastínicos de trayecto y calibre normales. Calcificaciones parietales en arco aórtico y aorta descendente. No se observan linfonodos mediastínicos aumentados de tamaño. Linfonodos hiliares derechos calcificados. Esqueleto torácico sin lesiones traumáticas ni infiltrativas evidentes.
Impresión: Nódulos pulmonares de comportamiento benigno (estables por más de 2 años). Ateromatosis aórtica.